TC DE TÓRAX

DESCRIPCIÓN DE HALLAZGOS:
Tráquea y bronquios principales permeables. Engrosamiento difuso de las paredes bronquiales, mayor en las bases. No se observa focos de condensación. Nódulos sólidos menores a 4 mm en el segmento basal lateral del LII (imágenes 204, 212), lateral del lóbulo medio (196) y segmentos basales posterior y lateral del LID (imagen 239 y 264). Nódulo subsólido de 6 mm en el segmento basal posterior del lóbulo inferior derecho (imagen 252). Atelectasia parcial del lóbulo medio, con bronquio principal permeable y de calibre conservado. No se observa derrame pleural. Grandes vasos mediastínicos de calibre y trayecto conservado. Ateromatosis cálcica del cayado aórtico y aorta descendente. Corazón de tamaño normal. No se identifica derrame pericárdico. No hay presencia de linfonodos mediastínicos mayores de 10 mm. Esqueleto torácico sin lesiones infiltrativas.

IMPRESIÓN:
Pequeños nódulos sólidos pulmonares bilaterales y nódulo subsólido basal derecho, de naturaleza indeterminada. Atelectasia parcial del lóbulo medio. Ateromatosis aórtica.